Tomografía computada de tórax
Hallazgos: Árbol traqueo bronquial principal permeable. Tubo traqueal con su extremo distal a nivel de la carina. Se confirma compromiso pulmonar difuso caracterizado fundamentalmente por áreas de relleno alveolar y opacidad en vidrio esmerilado que comprometen ambos campos pulmonares con respeto relativo de los segmentos basales del lóbulo inferior izquierdo. Hay escasas imágenes de engrosamiento septal. No observo áreas de panalización. Derrame pleural bilateral de leve cuantía. Mínimo neumotórax derecho. Tubo de drenaje pleural dirigido a ambos hemitórax y drenaje mediastínico subcifoideo. En el mediastino hay un aumento leve posiblemente post quirúrgico de la densidad del tejido adiposo, hay una colección mediastínica anterior y lateral derecha, con densidad en rango líquido, y que alcanza un espesor de aproximadamente 2 cm. Catéter de arteria pulmonar por vía yugular interna derecha con extremo distal en el tercio proximal de la arteria interlobar. Vía venosa yugular interna derecha con extremo distal en cava superior. Válvula protésica mitral y tricuspidea. Corazón levemente aumentado de tamaño, dilatación importante de vena cava superior e inferior. Los cortes que incluyen abdomen se observa ascitis moderada perihepática y periesplénica.
Impresión: Control post operatorio, compromiso pulmonar difuso, en cuyo diagnóstico diferencial se incluyen la hemorragia alveolar, el daño alveolar difuso y la neumonia multifocal. Mínimo neumotórax derecho. Derrame pleural de leve cuantía bilateral. Colección liquida laminar mediastínica anterior. Ascitis leve.